HALLAZGOS:
Árbol tráqueo-bronquial principal permeable. No se observa imágenes de condensación. Nódulo pulmonar de 3 mm. ubicado en el segmento anterior. (Imagen 146). Quiste de 15 mm ubicado a nivel de la cisura mayor derecha. Engrosamiento bronquial, septal y cisural bilateral, principalmente visible en regiones apicales y basales. Derrame pleural moderado derecho, sin signos de tabicación y sin engrosamiento pleural. Aumento atenuación en vidrio esmerilado en segmentos basales del lóbulo inferior derecho asociado disminución de volumen en estos segmentos. Aorta de trayecto y calibre conservado. Placas de ateroma en el cayado y aorta descendente. Tronco de la arteria pulmonar de 29 mm. Aumento global del tamaño del corazón, principalmente en relación al ventrículo izquierdo. Marcapaso en región pectoral izquierda con electrodos en aurícula, ventrículo derecho y seno coronario. Leve derrame pericárdico. Linfonodos mediastínicos prominentes. Estructura ósea sin lesiones destructivas o infiltrativas.

IMPRESIÓN:
Hallazgos compatibles con edema pulmonar. Moderado derrame pleural derecho. Cardiomegalia. Leve derrame pericárdico. Aterosclerosis aórtica.